DESCRIPCIÓN DE HALLAZGOS:
Árbol tráqueo-bronquial principal permeable. Opacidades lineales irregulares de aspecto cicatricial, en ambos vértices pulmonares, asociadas a bronquiectasias por tracción. Algunas de estas bronquiectasias presentan impactación mucosa. Nódulo calcificado de 3mm en el segmento apical del lóbulo superior derecho. No se observa derrame pleural. Grandes vasos mediastínicos permeables de trayecto y calibre normal. Reservorio de quimioterapia en pared torácica anterior izquierda. No se observa linfonodos mediastínicos aumentados de tamaño. Corazón de tamaño normal.

IMPRESIÓN:
Nódulo calcificado a derecha, de aspecto benigno. Imágenes de aspecto cicatricial en ambos ápices pulmonares.